Descripción de hallazgos:
Árbol tráqueo-bronquial permeable. Persisten cambios cicatriciales apicales bilaterales y la atelectasia parcial del lóbulo medio la cual está asociada a bronquiectasias cilíndricas. Algunas bronquiectasias tubulares del lóbulo inferior izquierdo, vistas en examen previo. Persiste el nódulo mixto del segmento basal anterior del lóbulo inferior izquierdo, mide 12 mm en su diámetro mayor, presenta contornos mal definidos y broncograma aéreo, muestra cierta disminución del componente en vidrio esmerilado (imagen 96). Nódulo de 2 mm en el segmento superior del lóbulo inferior derecho (imagen 89). Dos nódulos de 4 mm en el segmento basal lateral del lóbulo inferior derecho (imagen 117 y 122). Nódulo 3 mm en la língula (imagen 84). Pequeños nódulos calcificados bilaterales, benignos. Superficies pleurales normales sin derrame. Grandes vasos mediastínicos de trayecto y calibre conservado. Ateromatosis de la pared aórtica y de las arterias coronarias. Corazón de tamaño normal. Persiste leve derrame pericárdico. Persiste lesión polilobulada de aspecto quístico mediastínica anterior de similares características que en examen previo. Linfonodos hiliares y mediastínicos de tamaño normal, algunos calcificados, sin cambios respecto a examen previo. No se visualizan lesiones óseas .

Impresión:
Nódulo pulmonar mixto persistente en el LII de aspecto sospechoso. Lesión mediastínica anterior de baja densidad, que puede corresponder a un quiste o a receso pericárdico, sin cambios. Pequeños nódulos pulmonares bilaterales de naturaleza indeterminada, sin cambios. Bronquiectasias en el LM y LII. Atelectasia parcial del lóbulo medio.